INFORME DE TC DE TÓRAX

HALLAZGOS:
Tráquea y bronquios principales permeables. Múltiples focos de relleno alveolar bilaterales, que predominan en lóbulo superior derecho, condensación atelectásica del lóbulo inferior izquierdo. No se demostró lesiones pulmonares cavitadas o nódulos. Derrame pleural bilateral de moderada cuantía, sin evidencia de encapsulamiento. Reservorio subcutáneo pared torácica superior derecha con extremo distal en aurícula derecha. Vía venosa subclavia izquierda con extremo distal en aurícula derecha. Sonda enteral por esófago torácico con extremo distal a nivel gástrico. También aspecto postquirúrgico en anastomosis esofagoyeyunal. No observo adenopatías mediastínicas. El tronco de la arteria pulmonar mide 30 mm. Aorta torácica de calibre normal. No se demostró lesiones óseas destructivas.

IMPRESIÓN:
Compatible con neumonía multifocal, asociada a moderado derrame bilateral. Algunos signos de hipertensión pulmonar.